Tomografía computada de tórax

Hallazgos:
Vía aérea principal permeable. No se observa imágenes de condensación. Pequeños nódulos pulmonares derechos, menores de 3 mm, sin cambios respecto a examen previo. No se observa derrame pleural ni neumotórax. Grandes vasos mediastínicos de trayecto y calibre normales. Como variante la arteria vertebral izquierda se origina del arco aórtico. No se observa linfonodos mediastínicos mayores de 10 mm.

Impresión:
Pequeños nódulos pulmonares derechos, estables con respecto a examen previo.